Descripción de hallazgos:
Vía aérea principal permeable. No se observan imágenes de condensación. Atelectasias subsegmentarias en lóbulos inferiores. Algunos nódulos pulmonares bilaterales el mayor de 6 mm en el segmento medial del lóbulo medio, con broncograma en su interior. Opacidades nodulares centrolobulillares con distribución en árbol en brote en el lóbulo medio y lóbulo inferior derecho. Pequeño foco de enfisema en el segmento posterior del lóbulo superior derecho. No se observa derrame pleural ni neumotórax. Grandes vasos mediastínicos de calibre normal. Calcificaciones parietales aórticas. Como variante, de la arteria vertebral izquierda se origina del arco aórtico. Corazón de tamaño normal. Calcificaciones en arterias coronarias. Linfonodos mediastínicos de tamaño normal. Linfonodos hiliares bilaterales de hasta 9 mm a izquierda. Hernia hiatal por deslizamiento. Reservorio de quimioterapia en pared torácica anterior izquierda con catéter con extremo en vena cava superior.

Impresión:
Signos inflamatorios bronquiales derechos. Pequeños nódulos pulmonares bilaterales de naturaleza indeterminada. Ateromatosis cálcica aórtica y de arterias coronarias. Hernia hiatal por deslizamiento.